Informe de TC de tórax
Descripción de hallazgos: Examen técnicamente adecuado, con buena opacificación de la arteria pulmonar y sus ramas. No se observan defectos de llene en el árbol arterial pulmonar compatibles con trombos. Tronco de la arteria pulmonar de 25 mm de diámetro. Cámaras cardiacas de tamaño conservado, con relación VD/VI < 1. Grandes vasos mediastínicos sin alteraciones. No se observan linfonodos mediastínicos aumentados de tamaño. Leve derrame pericárdico. Moderado derrame pleural izquierdo con engrosamiento pleural que presenta realce tras la administración de contraste, y con contenido hidroaéreo, heterogéneo, que se asocia a disminucion de volumen del parénquima suprayacente. Leve derrame pleural derecho. Árbol traqueo-bronquial principal permeable. Pulmones adecuadamente insuflados. Focos de relleno alveolar y opacidades en vidrio esmerilado, de distribución peribroncovascular, parcheado, asociado a engrosamiento septal discretamente nodular, de distribución difusa bilateral. Esqueleto torácico sin lesiones traumáticas ni infiltrativas evidentes.
Impresión diagnóstica: Examen sin evidencias de tromboembolismo pulmonar. Derrame pleural complejo izquierdo, sugerente de empiema. Signos de linfangitis carcinomatosa. Imagenes nodulares de relleno alveolar de distribucion peribroncovascular, que pueden estar en el mismo contexto. El diagnostico diferencial sugiere proceso inflamatorio-infeccioso intercurrente. Valorar en contexto clinico. Leve derrame pleural derecho. Leve derrame pericárdico.